Informe de TC de tórax

Descripción de hallazgos:
Árbol traqueo bronquial principal permeable. Evaluación de parénquima pulmonar limitado por artefacto de movimiento respiratorio, en estas condiciones no identifico foco de condensación. Atelectasia pasiva de segmentos basales de ambos lóbulos inferiores. Derrame pleural bilateral de leve cuantía. No observo neumotórax. Opacidades pulmonares parenquimatosas lineales en lóbulo medio e inferior derecho, probablemente cicatriciales. Aorta, arteria pulmonar de calibre normal. Adenopatías para traqueales inferiores de hasta 10 mm y en la región subcarinal. Derrame pericárdico laminar. Sonda enteral por esófago torácico con extremo distal dirigido al abdomen. Tubo traqueal bien posicionado. Vía venosa a derecha con extremo distal a nivel de la cava superior.